Tomografía computada de tórax

Hallazgos:
Árbol traqueo bronquial principal permeable. Valoración de parénquima pulmonar muy limitada por extensos artefactos de movimiento respiratorio. En estas condiciones se reconoce un foco de relleno alveolar que compromete segmentos basales del lóbulo inferior derecho, leve derrame pleural bilateral. Adenopatía hiliar izquierda de 6 mm. Aorta, arteria pulmonar de calibre normal. Corazón de tamaño normal. No hay derrame pericárdico. Sonda enteral por esófago torácico con extremo distal dirigido al abdomen.

Impresión diagnóstica:
Foco de condensación de lóbulo inferior derecho. Derrame pleural bilateral de leve cuantía.